TC de tórax
Hallazgos: Vía aérea principal permeable. Leve engrosamiento bronquial. No se observa imágenes de condensación ni nódulos sospechosos.. Nódulo sólido de 4 mm en el segmento basal posterior del LID (imagen 270), sin cambios al comparar con estudios previos desde el año 2012. Superficies pleurales y pericardio sin alteraciones. Corazón de tamaño normal. Grandes vasos mediastínicos de trayecto y calibre conservados. No se observa linfonodos mediastínicos ni axilares aumentados de tamaño. Esqueleto torácico sin lesiones infiltrativas ni traumáticas evidentes. Lesiones hipodensas hepáticas ya conocidas, sin cambios significativos.
Impresión diagnóstica: Pequeño nódulo en el LID que se controla, estable desde 2012 y de comportamiento benigno.